Hallazgos:
Vía aérea principal permeable. No se identifican focos de condensación. Nódulos pulmonares bilaterales que varían entre 3 y 5 mm., mayor de ellos ubica en el lóbulo inferior derecho (imagen 116). Tenues opacidades intersticiales reticulares periféricas difusas, mayores hacia las bases, asociado a aumento atenuación en vidrio esmerilado. No se observan bronquiectasias por tracción o panal. No se observa derrame ni engrosamientos pleurales. Corazón de tamaño normal. Grandes vasos del mediastino de calibre normal. Ateromatosis aórtica. No se identifican adenopatías del mediastino. Espondilosis, discopatía degenerativa y artrosis facetarias multisegmentarias. No se observan lesiones óseas destructivas.

Impresión:
Nódulos pulmonares de naturaleza indeterminada que según informe anterior estarían de similar tamaño. Signos de enfermedad pulmonar intersticial sin características típicas de neumonía intersticial usual. Podría corresponder a una enfermedad intersticial relacionada al tabaco o una NSIP. Ateromatosis aórtica.